Informe de TC de tórax

Hallazgos:
Vía aérea central permeable. Pulmones parcialmente insuflados, presentando leve enfisema de predominio lóbulos superiores. Banda de atelectasia del lóbulos inferiores. Corazón, grandes vasos mediastínicos de calibre y trayecto normal, calcificación moderada a severa de la aorta y coronarias. No se demostró adenopatías mediastínicas. La 12ª vértebra dorsal muestra disminución de altura y colapso de plataforma superior. Derrame pleural laminar en ambas bases. Pericardio fino, sin derrame.

Impresión:
Sin evidencia de diseminación torácica. Fractura flexo compresiva dorsal baja. Ateromatosis aortocoronaria. Leve derrame pleural. Leve enfisema.